Descripción de hallazgos:
Vía aérea principal permeable. Disminución de calibre de la tráquea subglótica, en estas imágenes con diámetro mínimo de 8 x 13 mm, de pared levemente engrosada y morfología irregular, con compromiso de la pared posterior. No se observa focos de condensación ni nódulos pulmonares, tampoco derrame pleural. Grandes vasos mediastínicos de calibre normal. Corazón de tamaño normal, no se observa derrame pericárdico. No se identificaron adenopatías. Sin lesiones óseas de carácter agresivo.